TC de tórax
Antecedentes: Shock séptico de foco pulmonar. Glioblastoma operado. Se compara con tomografía computada del 17/03/2020.
Descripción de hallazgos: Árbol traqueo-bronquial principal permeable, con algunas secreciones traqueales. Tubo traqueal con extremo distal a 41 mm de la carina. Persisten los focos de condensación en los lóbulos inferiores, discretamente mayor a derecha. Han aparecido nuevos focos en vidrio esmerilado en segmento apico-posterior del lóbulo superior, en el lóbulo inferior izquierdo y otro pequeño foco en segmento anterior del lóbulo superior derecho. Leve derrame pleural a derecha. Corazón de tamaño normal, sin derrame pericárdico. No se observan linfonodos madiastínicos mayores de 10 mm. Catéter central derecho con extremo distal en vena cava superior. Sonda enteral avanzada a abdomen. Secuelas de fracturas costales derechas. Esclerosis y fractura por aplastamiento de T7 con aire en su interior, con leve pérdida del alineamiento del muro posterior vertebral, sin cambios.
Impresión: Enfermedad pulmonar multifocal posiblemente de naturaleza infecciosa, con discreto aumento respecto a examen previo.